TC DE TÓRAX

DESCRIPCIÓN DE HALLAZGOS:
Examen limitado técnicamente por artefactos de movimiento del paciente. Árbol tráqueo bronquial principal permeable. Atelectasia fibrosas en ambos ápices asociada a calcificaciones de aspecto residual, mayor a derecha. Múltiples nódulos calcificados bilaterales de hasta 6 mm.Se identifican áreas de disminución de atenuación pulmonar con menos vascularización que se acentúan en fase aspirativa pulmonar de predominio en lóbulos superiores. No se observan imágenes de condensación. Atelectasia subsegmentarias bibasales lóbulo medio y língula. Corazón de tamaño normal. Superficies pericárdicas sin alteraciones. Calcificaciones parietales coronarias. No observo linfonodos mediastínicos aumentados de tamaño. Grandes vasos mediastínicos de calibre conservado. Ateromatosa cálcica de aorta. Tronco de arteria pulmonar mide 28 mm. Imagen hipodensa en el lóbulo tiroídeo derecho de 10 mm. Columna dorsal se identifica incurvación escoliótica en el decúbito de convexidad a derecha asociada a cambios degenerativos disco-osteofíticos multisegmentarios.

IMPRESIÓN DIAGNÓSTICA:
Signos secuelares de TBC antigua según lo descrito. Signos de obstrucción de la vía aérea distal (bronquiolitis constrictiva). Ateromatosis aórtica y coronaria.